TC de tórax
Hallazgos: Arbol traqueobronquial principal permeable. Grandes vasos mediastínicos de calibre y trayecto normal. Calcificaciones en arterias coronarias y en válvula aórtica. Pulmones adecuadamente insuflados sin imágenes de condensación. Numerosos nódulos pulmonares bilaterales de distinto tamaño, el mayor de ellos de 13 mm en el segmento medial del lóbulo medio. El nódulo previamente descrito de 14 mm en el segmento basal posterior del lóbulo inferior izquierdo actualmente mide 11 mm, sin embargo, dos nódulos que median 4 mm actualmente han aumentado al doble su diámetro. No se observan linfonodos mediastínicos aumentados de tamaño. No se observa derrame pleural ni neumotórax. Corazón de tamaño normal. Leve derrame pericárdico. Nódulo tiroideo izquierdo de 16 mm. Nódulo hiperdenso de 16 mm en la glándula submaxilar derecha.
Impresión: Control de nódulos pulmonares con crecimiento de algunos y regresión del de mayor tamaño. Ateromatosis cálcica aórtica y coronaria. Nódulo tiroideo. Nódulo maxilar derecho.